TC DE TÓRAX

ANTECEDENTES:
Control de nódulo pulmonar. Se compara con tomografía de agosto de 1016.

HALLAZGOS:
Se ha resuelto los focos de condensación visualizados en estudio previo. Banda atelectásicas basales derechas. Ascenso del hemidiafragma derecho. Persiste un nódulo 4 mm en el lóbulo superior izquierdo (imagen 120), y nódulo de 6 mm en el lóbulo inferior izquierdo (imagen 218), sin cambios al comparar con estudio anterior. No se observan otros nódulos. Enfisema pulmonar centrolobulillar y paraseptal mayor en las regiones superiores. No se observa derrame o engrosamiento pleural. Aorta torácica y arteria pulmonar de calibre conservado. Corazón de tamaño normal. No se observan adenopatías hiliares o mediastínicas. Linfonodos cervicales inferiores y axilares normales. Estructura ósea sin lesiones destructivas o infiltrativas.

IMPRESIÓN DIAGNÓSTICA:
Nódulos pulmonares sin cambios al comparar con estudio previo. Enfisema pulmonar.